TC de tórax

Descripción de hallazgos:
Árbol tráqueo-bronquial principal permeable. Grandes vasos mediastínicos de trayecto y calibre normal. Tronco de la arteria pulmonar mide 18 mm. Pulmones bien insuflados. Enfermedad pulmonar difusa caracterizada predominantemente por vidrio esmerilado, asociado a escasas bronquiolectasias por tracción (que indican fibrosis) y pequeñas formaciones quísticas. No se observa panal. La distribución en el eje craneo caudal es de predominio basal y en el plano axial es predominantemente periférico. Pequeños nódulos calcificados menores de 5 mm en ambos lóbulos superiores. No se observa derrame pleural. No se observa linfonodos mediastínicos aumentados de tamaño. Corazón de tamaño normal. Dilatación del esófago.

Impresión diagnóstica:
Signos de enfermedad pulmonar difusa asociada a enfermedad del tejido conectivo. Puede corresponder a NSIP, aunque la presencia de pequeños quistes también hace plantear la posibilidad de neumonía descamativa asociada a enfermedad del tejido conectivo. Dilatación del esófago. Arteria pulmonar de calibre normal.